TC DE TÓRAX

HALLAZGOS:
Árbol traqueo-bronquial principal permeable. No se observan imágenes de condensación ni nódulos sospechosos. Engrosamiento septal liso difuso. Atelectasia subsegmentaria basal derecha. Superficies pleurales y pericardio sin alteraciones. Corazón de tamaño normal. Grandes vasos mediastínicos de trayecto y calibre normales. No se observan linfonodos mediastínicos aumentados de tamaño. Menor longitud del arco anterior de la séptima costilla derecha, posiblemente en contexto post quirúrgico.

IMPRESIÓN DIAGNÓSTICA:
Sin evidencia de lesiones quísticas intratorácicas. Leve engrosamiento septal que puede estar en el contexto de congestión pulmonar.